Informe de TC de tórax

Hallazgos:
Fracturas de asas de alambre de esternotomía. Se observa dehiscencia de esternotomía, con colección periférica que no compromete mediastino y se asocia a interrupción de la cortical ósea adyacente. No presenta cambios respecto a estudio previo. Árbol tráqueo-bronquial principal permeable. Grandes vasos mediastínicos de trayecto y calibre normal. Pulmones bien insuflados, sin imágenes de condensación. Nódulo sólido de 5 mm en el lóbulo superior derecho descrito en exámenes previos. Enfisema paraseptal y centrolobulillar. Leve disminución del derrame pleural izquierdo. No se observa linfonodos mediastínicos aumentados de tamaño. Corazón de tamaño normal. Calcificaciones pericárdicas. Ginecomastia

Impresión diagnóstica:
Dehiscencia de esternotomía con signos sugerentes de osteomielitis sin cambios significativos. Derrame pleural izquierdo de menor cuantía que en examen previo. Nódulo pulmonar indeterminado.